Hallazgos: Árbol tráqueo-bronquial principal permeable. Grandes vasos mediastínicos de trayecto y calibre normal. Pequeños nódulos pulmonares calcificados bilaterales. Nodulo poligonal de 2,6 mm de diámetro en el segmento lateral del lobulo medio. No se observa derrame pleural. No se observa linfonodos mediastínicos aumentados de tamaño. Corazón de tamaño normal.
Impresión diagnóstica: Nódulos pulmonares calcificados de aspecto benigno. Pequeño nódulo poligonal en el lobulo medio, que posiblemente corresponde a linfonodo intrapulmonar.